INFORME DE TC DE TÓRAX
ANTECEDENTES CLÍNICOS: Disnea en estudio.
DESCRIPCIÓN DE HALLAZGOS: Examen técnicamente adecuado, con buena opacificación de la arteria pulmonar y sus ramas. No se observan defectos de llene en el árbol arterial pulmonar compatibles con trombos. Tronco de la arteria pulmonar de 26 mm de diámetro. Corazón de tamaño normal, con relación VD/VI < 1. Grandes vasos mediastínicos sin alteraciones. No se observan linfonodos mediastínicos aumentados de tamaño. Derrame pleural laminar a izquierda. Pericardio sin alteraciones. Árbol traqueo-bronquial principal permeable. Pulmones hipoinsuflados, atelectasias subsegmentarias en los segmentos posteriores de ambos lóbulos inferiores y en la língula. Esqueleto torácico sin lesiones traumáticas ni destructivas.
IMPRESIÓN: Examen sin evidencias de tromboembolismo pulmonar. Derrame pleural laminar izquierda. Pulmones hipoinsuflados con atelectasias subsegmentarias bibasales.